Antecedentes clínicos de hernia hiatal. Hallazgos. Tráquea y bronquios de calibre normal, permeables. Engrosamiento de casquetes con pleurales apicales bilaterales. Banda atelectásica subsegmentaria en lóbulo inferior izquierdo. Quiste pulmonar aislado de 7 mm. Nódulos en vidrio esmerilado mal delimitados de 7 mm segmento basal posterior, de 8 mm apical en lóbulo superior derecho y 8 mm en língula. No se identifican áreas de condensación ni otras lesiones nodulares pulmonares. Algunos tapones mucosos bronquiolares distales bilaterales. No se observa derrame pleural. Corazón de tamaño normal. Arteria pulmonar de calibre normal. Aorta calibre y trayecto normales, con placas de ateroma calcificadas de pared. Tronco vasculares supraaórticos calibres normales. No se identifican adenopatías en el mediastino. No hay evidencias de hernia hiatal por deslizamiento categórica en reposo. No se identifican lesiones óseas. Leve asimetría anterior de tórax con prominencia de uniones costo-condrales derechas.
Impresión: Algunos tapones mucosos bronquiolares distales probablemente determinado por leve enfermedad de la vía aérea pequeña. Nódulos en vidrio esmerilado , de naturaleza indeterminada. Leve ateromatosis aórtica.